Hallazgos: Vía aérea principal permeable. Secreciones en el lumen de la tráquea. Leve engrosamiento de paredes bronquiales y discreta dilatación bronquial en los lóbulos inferiores. No se observa focos de condensación ni nódulos pulmonares sospechosos. Finas bandas atelectásicas bibasales. Superficie pleural lisa, sin derrame. Aumento de calibre del tronco de la arteria pulmonar, mide 32 mm, restantes vasos del mediastino conservado. Corazón levemente aumentado de tamaño, no se observa derrame pericárdico. Calcificaciones en arterias coronarias, en la raíz aórtica y aorta descendente. Nódulo mediastínico anterior sólido, con una calcificación puntiforme, de 12 mm. No se observa otros linfonodos mediastínicos aumentada de tamaño. Esqueleto torácico sin lesiones infiltrativas. Nódulo hipodenso en el domo hepático de aspecto quístico, de 17 mm.
Impresión: Dilatación del tronco de la arteria pulmonar. Cardiomegalia leve. Nódulo mediastínico anterior, que puede corresponder a linfonodo levemente aumentado de tamaño. Ateromatosis aortocoronaria.